TC DE TÓRAX

DESCRIPCIÓN DE HALLAZGOS:
Vía aérea central permeable. Parénquima pulmonar poco insuflado, presentando atelectasias subsegmentarias de ambos lóbulos inferiores. Leve derrame pleural bilateral. Corazón y vasos mediastínicos de calibre y trayecto conservados. Ateromatosis cálcica aórtica y de troncos supraaórticos. Trombosis no oclusiva de la vena subclavia izquierda. Catéter yugular derecho con extremo en aurícula derecha. No observo lesión ósea traumática ni destructiva.

IMPRESIÓN DIAGNÓSTICA:
Trombosis venosa subclavia izquierda. Ateromatosis aórtica. Derrame pleural bilateral de leve cuantía asociado a atelectasia bibasal.